Tomografía computada de tórax

Hallazgos:
Árbol traqueo-bronquial principal permeable. Pulmones adecuadamente insuflados, sin imágenes de condensación ni nodulos mayores a 3 mm. Enfisema paeraseptal apical bilateral incipiente. Superficies pleurales y pericardio sin alteraciones. Corazón de tamaño normal. Grandes vasos mediastínicos de trayecto normal. La porción ascendente de la aorta mide hasta 40 mm. Ateromas calcificados aorticos. No se observan linfonodos mediastínicos aumentados de tamaño. Esqueleto torácico sin lesiones. Incidentalmente en el segmento IV A del hígado se aprecia lesión focal hepática hipodensa, que mide 23 mm.

Impresión diagnóstica:
Control de ca. de sigmoides, sin evidencias de diseminación intratoracica. Incipiente enfisema paraseptal apical bilateral. Dilatación de la aorta ascendente. Ateromatosis calcificada aortica. Lesión focal hepática, que se sugiere evaluar en forma dirigida.